Informe de TC de tórax

Hallazgos:
Árbol traqueo-bronquial principal permeable. Enfisema centrolobulillar y paraseptal moderado. Opacidades en vidrio esmerilado bilaterales asociadas a retículo, mayores a derecha, sin gradiente ápico -basal. No se observa panalización. Nódulos sólidos en el lóbulo inferior izquierdo, de 5 mm (imagen 74), 7 mm (imagen 90) y 8 mm (imagen 92). No se observa nódulos sospechosos. Superficies pleurales sin alteraciones. Leve derrame pericárdico. Corazón de tamaño normal. Grandes vasos mediastínicos de trayecto y calibre normales. Prominencia de arterias bronquiales en el mediastino superior. Ateromatosis aórtica y coronaria. No se observan linfonodos mediastínicos aumentados de tamaño. Esqueleto torácico sin lesiones traumáticas ni infiltrativas evidentes. Imágenes hipodensas hepáticas de hasta 8 mm, que puede corresponder a quistes.

Impresión:
Enfisema pulmonar. Vidrio esmerilado bilateral que pudiera ser de origen inflamatorio estar en contexto de enfermedad pulmonar difusa. Nódulos sólidos en el Lóbulo inferior izquierdo, de naturaleza indeterminada. Ateromatosis aórtica y coronaria.